DESCRIPCIÓN DE HALLAZGOS: Árbol traqueo-bronquial principal permeable. Parénquima pulmonar sin imágenes de condensación. Opacidades de aspecto atelectásico subsegmentarias basales posteriores del LII. Tenue opacidad nodular subsólida de 5 mm en el segmento posterior del LSD (imagen 92). No se identifican otros nódulos pulmonares mayores de 3 mm. Superficie pleural y pericardio sin alteraciones. Corazón de tamaño normal. Grandes vasos mediastínicos de trayecto y calibre normal. Escasas calcificaciones parietales en el arco aórtico y en origen de la arteria subclavia izquierda. Linfonodos mediastínicos de tamaño conservado. No se observan lesiones óseas traumáticas ni destructivas evidentes en el esqueleto torácico
IMPRESIÓN: Pequeña nódulo subsólido derecho, indeterminado. Mínima ateromatosis aórtica y de vasos supraaórticos.